Informe de TC de tórax

Descripción de hallazgos:
Granulomas calcificados en ambos pulmones sin significado patológico. Persiste el pequeño nódulo en el lóbulo medio, sin cambios al comparar con estudio previo. No se han agregado otros nódulos pulmonares. Enfisema y signos de enfermedad intersticial, sin variaciones significativas. Grandes vasos de configuración y calibre normal. No se observan linfonodos hiliares o mediastínicos aumentados de tamaño. Corazón de tamaño normal.

Impresión:
Control Ca de colon. Pequeño nódulo pulmonar en el lóbulo medio sin cambios al comparar con controles previos. Enfisema y enfermedad pulmonar intersticial sin variación.